Descripción de hallazgos:
Tráquea y bronquios principales permeables. No observo bronquiectasias. No se observan focos de consolidación pulmonar. Nódulo sub-solido mal delimitado en segmento anterior del lóbulo superior izquierdo, de aproximadamente 12 mm en su eje mayor (Imagen 112). Nódulo sólido de forma irregular en el lóbulo superior izquierdo, de 5 mm (imagen 99). Algunas opacidades subpleurales lineares mal definidas bibasales posteriores que desaparecen en serie realizada en decúbito prono, persistiendo algunas en relación a la cisura mayor derecha y posteromediales derechas en parénquima adyacente a cambios degenerativos dorsales. Superficie pleural y pericárdica de aspecto normal. Grandes vasos mediastínicos de grosor y trayecto normales. Ateromatosis calcificada aortica y en porción proximal de arteria subclavia izquierda. No se observan linfonodos aumentados de tamaño. Cambios degerativos en columna dorsal. Esqueleto torácico sin lesiones traumáticas ni infiltrativas evidentes.

Impresión diagnóstica:
Nódulos pulmonares de naturaleza indeterminada, dadas sus características se sugiere controlar con tomografía computada en 3 o 6 meses. Ateromatosis aortica.